Hallazgos:
Vía aérea principal permeable. Cánula traqueal a 42 mm de la carina. Tapón mucoso cercano origen del bronquio fuente derecho, que ocupa menos del 50% del lumen. Bronquio fuente derecho y segmentarios distales permeables. Se ha resuelto parte del compromiso pulmonar determinado principalmente por los focos de condensación, los cuales en este control se observan limitados al aspecto más basal y posterior de ambos lóbulos inferiores. En lóbulos superior izquierdo, lóbulo medio y periferia del lóbulo superior derecho se aprecian algunas imágenes de relleno alveolar y vidrio esmerilado donde antes eran visibles los focos de condensación de mayor tamaño. Este compromiso se acompaña de disminución del volumen pulmonar, dilatación y distorsión de la arquitectura bronquial, lo cual persiste sin mayores cambios. No han aparecido nuevos focos de condensación. Grandes vasos mediastínicos de calibre normal. Corazón de tamaño normal, sin derrame pericárdico. Tubo de drenaje en cavidad pleural derecha. Derrame pleural izquierdo laminar. Linfonodos mediastínicos sin cambios. Catéter central periférico izquierdo con extremo distal en vena cava superior. Esqueleto torácico sin lesiones agresivas.

Impresión diagnóstica:
Compromiso pulmonar multifocal con signos de organización, que muestra disminución de los focos de condensación y persistencia de la diminución de volumen y de la distorsión bronquial. Tapón mucoso, cercano al origen del bronquio fuente derecho.